Informe de TC de tórax

Hallazgos:
Árbol traqueo-bronquial principal permeable. Leve engrosamiento bronquial difuso. No se observa imágenes de condensación. Pequeña banda atelectásica lingular inferior. Nódulo sólido de 3 mm (imagen 146) en segmento superior de LID. Superficies pleurales y pericardio sin alteraciones. Corazón de tamaño normal. Placas cálcicas en vasos coronarios izquierdos. Grandes vasos mediastínicos de trayecto y calibre normales. No se observan linfonodos mediastínicos ni axilares aumentados de tamaño. Esqueleto torácico sin lesiones traumáticas ni infiltrativas evidentes.

Impresión:
Pequeño nódulo sólido en LID, inespecífico. Ateromatosis de vasos coronarios.